Informe de TC de tórax

Descripción de hallazgos:
Aorta torácica de calibre y trayecto conservados en todos sus segmentos. Medidas de la aorta: Segmento Medida (mm) Anillo valvular aórtico 34 Porción sinusal 35 Unión sino-tubular 37 Aorta ascendente proximal 32 Aorta ascendente distal 30 Arco aórtico transverso 27 Arco aórtico distal 25 Istmo 24 Aorta descendente 23 Aorta infradiafragmática 23 Aorta a la altura del tronco celíaco 20 Aorta a la altura de la arteria mesentérica superior 18 Aorta a la altura de las arterias renales 17 Aorta infrarrenal 16 Tronco de la arteria pulmonar de 34 mm de diámetro. No se identifica dilatación de las arterias bronquiales Corazón aumentado de tamaño, a expensas de las aurículas. Signos de reemplazo valvular aórtico - raíz aórtica. Calcificación en el anillo mitral. Ateromatosis cálcica de vasos supraorticos, aórticos y coronarias. Linfonodos mediastínicos aumentados de tamaño, paratraqueales superiores e inferiores derechas y subcarinales de hasta 17 mm, calcificaciones de linfonodos subaorticos. Árbol traqueo-bronquial principal permeable. Patrón en mosaico pulmonar bilateral, con tenue vidrio esmerilado en parche asociado a septos engrosados. No se observa panalización. No se observa imágenes de condensación ni nódulos sospechos. Esqueleto torácico sin traumáticas ni destructivas. Espondilosis dorsal. Suturas metálicas de estereotomía media, continuas, sin signos de fracturas.

Impresión:
Signos de hipertensión pulmonar. Cardiomegalia. Los hallazgos descritos en el parénquima pulmonar pueden estar en contexto de hipertensión pulmonar. Ateromatosis aortica- coronaria Adenopatías mediastínicas.